Tomografía computada de tórax
Hallazgos: Examen técnicamente adecuado, con buena opacificación de la arteria pulmonar y sus ramas. No se observan defectos de llene en el árbol arterial pulmonar compatibles con trombos. Tronco de la arteria pulmonar levemente dilatado, de 35 mm de diámetro. Cámaras cardiacas de tamaño conservado, con relación VD/VI < 1. Calcificaciones parietales en arterias coronarias. Grandes vasos mediastínicos sin alteraciones. Aorta torácica de calibre conservado con placas ateromatosas calcificadas. Múltiples adenopatías paratraqueales, subaórticas y retrocrurales presentes en examen anterior, las cuales han aumentado de tamaño respecto a estudio previo. Persiste colección de paredes definidas en el plano pleural adyacente al LI derecho, sin cambios. Masa pulmonar derecha con densidad de partes blandas que amputa el segmento posterior del lóbulo inferior derecho, sin cambios respecto a examen previo. Se han resuelto las áreas de vidrio esmerilado descritas vistas en estudio anterior. Esqueleto torácico sin lesiones. Catéter de quimioterapia con su extremo distal en tronco venoso braquiocefálico izquierdo.
Impresión diagnóstica: Examen sin evidencias de tromboembolismo pulmonar. Lesión sólida de aspecto neoplásico en lóbulo inferior pulmón derecho, sin cambios. Colección pleural derecha sin cambios. Múltiples adenopatías mediastínicas, de mayor tamaño respecto a examen previo. Ateromatosis aórtica.